TC de tórax
Hallazgos: Examen limitado artefacto de movimiento y por hipoinsuflación pulmonar. Árbol traqueo-bronquial principal permeable. Pulmones hipoinsuflados. Extensas áreas en vidrio esmerilado asociadas a focos de condensación, de predominio periféricas y bilaterales. No se observa neumotórax. Corazón de tamaño normal. Grandes vasos mediastínicos de trayecto y calibre normales. Linfonodos paratraqueales derechos, hiliares bilaterales y prevasculares de hasta 8 mm. No se observan adenopatías mediastínicas. Acuñamiento anterior del cuerpo vertebral de T7, T8 y acuñamiento posterior del cuerpo vertebral de T10. Osteocondrosis multisegmentaria del segmento torácico. Los hallazgos son sugerentes de enfermedad de Scheuermann. Hernia de Morgagni paramediana derecha.
Impresión diagnóstica: Presencia de áreas en vidrio esmerilado periféricas y bilaterales, asociadas a focos de condensación. Hallazgos altamente sospechosos de neumonía COVID 19.